Informe de TC de tórax
Descripción de hallazgos: Vía aérea principal permeable. Secreciones en el lumen de la tráquea y bronquios principales. Leve engrosamiento difuso de las paredes bronquiales. No se observa focos de condensación ni nódulos pulmonares de carácter sospechoso. Banda parenquimatosa atelectásica en el lóbulo medio. No se identifica derrame pleural. Grandes vasos mediastínicos de calibre normal. Corazón de tamaño normal, no se observa derrame pericárdico. Tampoco se identifica adenopatías. Sin lesiones óseas de carácter agresivo.
Impresión: Sin hallazgos patológicos.